TC de tórax
Hallazgos: Árbol traqueo-bronquial principal permeable. Leve dilatación bronquial cilíndrica basal izquierda. Pulmones sin imágenes de condensación. Estabilidad en el tamaño de los nódulos pulmonares visualizados en estudios previos, el mayor de ellos en el segmento apicoposterior del LSI, mide 13 mm (imagen 139). No han aparecido nuevos nódulos. Atelectasias subsegmentarias basales derechas. Superficies pleurales y pericardio sin alteraciones. Corazón de tamaño normal. Grandes vasos mediastínicos de trayecto y calibre normales. Ateromatosis cálcica aórtica. No se observan linfonodos mediastínicos ni axilares mayor de 10 mm. Esqueleto torácico sin lesiones infiltrativas ni traumáticas. Cambios degenerativos de la columna dorsal. Pequeños nódulos tiroideos, sin cambios. Reservorio de quimioterapia en región pectoral derecha con extremo distal del catéter en vena cava superior.
Impresión diagnóstica: Estabilidad de los nódulos pulmonares conocidos. Resto del estudio sin cambios significativos.